INFORME DE TC DE TÓRAX

DESCRIPCIÓN DE HALLAZGOS:
Árbol traqueo bronquial principal permeable. A nivel pulmonar se identifica múltiples imágenes quísticas bilaterales, de pared fina, de distribución aleatoria, la mayor de las cuales mide 43 mm en el segmento medial del lóbulo medio, algunas con finos tabiques en su interior. Se observa además opacidades reticulares bibasales, con algunos focos en vidrio esmerilado y leve engrosamiento septal interlobulillar. No se observa imágenes de condensación ni nódulos de carácter sospechoso. Superficies pleurales y pericardio sin alteraciones. Corazón de tamaño normal. Grandes vasos mediastínicos de trayecto y calibre conservados. Tronco de la arteria pulmonar de 29 mm de diámetro. Algunos linfonodos hiliares y mediastínicos de hasta 11 mm en el hilio derecho. Esqueleto torácico sin lesiones destructivas evidentes.

IMPRESIÓN DIAGNÓSTICA:
Enfermedad pulmonar quística, que, dados los antecedentes, puede corresponder a una neumonía intersticial linfocítica (LIP). Pequeñas adenopatías mediastínicas e hiliares.